Descripción de hallazgos: Árbol tráqueo-bronquial principal permeable. Pulmones adecuadamente insuflados sin imágenes de condensación. Nódulo subsólido en el segmento anterior del lóbulo superior izquierdo (imagen 95) de bordes espiculados, con componente sólido que mide aproximadamente 9 mm y que ha aumentado de tamaño respecto a estudio previo de Febrero 2016. Atelectasia subsegmentaria apical derecha. Corazón de tamaño normal. No se observa derrame pericárdico. Grandes vasos mediastínicos de trayecto y calibre normal. No se observan linfonodos mediastínicos aumentados de tamaño. Esqueleto dorsal sin lesiones traumáticas ni infiltrativas evidentes. Espondilosis dorsal. Tiroides de estructura heterogénea.
Impresión: Nódulo subsólido pulmonar izquierdo que ha aumentado de tamaño respecto a estudio de Febrero 2016, que puede corresponder a una lesión neoplásica. Se sugiere considerar estudio histológico.